TOMOGRAFÍA COMPUTADA DE TÓRAX

ANTECEDENTES:
No disponibles en orden médica. Se compara con examen de 2014.

HALLAZGOS:
Vía aérea principal permeable. No se observa focos de condensación. Moderado enfisema pulmonar de predominio en lóbulos superiores, con bulas apicales de hasta 10 cm a izquierda. Persisten algunos pequeños nódulos pulmonares bilaterales, el mayor de 6 mm en la periferia del LII (imagen 130), que previamente medía 5 mm. No se observa derrame pleural ni neumotórax. Grandes vasos mediastínicos permeables y de calibre normal. Corazón de tamaño conservado. Linfonodos mediastínicos de tamaño normal. Persiste masa sólida de baja densidad, con calcificaciones gruesas en el mediastino posterior, aparentemente en relación a la pared del esófago, sin variaciones significativas de tamaño. Esqueleto torácico sin lesiones destructivas.

IMPRESIÓN:
Enfisema pulmonar buloso. Nódulos pulmonares bilaterales de naturaleza indeterminada, uno de ellas de discreto mayor tamaño. Masa mediastínica posterior sin variaciones.